TC de tórax

Descripción de hallazgos:
Nódulo con densidad de partes blandas en el mediastino anterior ubicado anterior a la aorta ascendente no presenta cambios significativos. Árbol tráqueo bronquial principal permeable. Material de sutura y atelectasias subsegmentarias en el segmento lingular y segmentos basales del lóbulo inferior izquierdo, sin cambios. No observo focos de condensación ni nódulos pulmonares sospechosos. No observo derrame pleural ni derrame pericárdico. Corazón de tamaño normal. Grandes vasos mediastínicos de calibre normal. Esqueleto torácico sin lesiones traumáticas ni infiltrativas evidentes. Reservorio de quimioterapia ubicado en hemitórax superior derecho, con extremo distal en la vena cava superior.

Impresión diagnóstica:
Tumor mediastínico resecado, sin evidencias de recidiva local. Nódulo mediastínico anterior, sin cambios significativos.